TC DE TÓRAX

DESCRIPCIÓN DE HALLAZGOS:
Árbol traqueo-bronquial principal permeable. Pulmones sin imágenes de condensación. Persistencia de la opacidad nodular subsólida de contornos irregulares y con un área cistoídea irregular, de 13 mm en el segmento superior del lóbulo inferior izquierdo (imagen 202), sin cambios significativos en morfología y tamaño. Persisten nódulos subsólidos en vidrio esmerilado de 6 mm en segmento apical de lóbulo superior derecho (imagen 95) y otro en língula (imagen 179), sin cambios significativos. Se mantienen las opacidades micronodulares en vidrio esmerilado en la periferia de los lóbulos superiores, sugerentes de bronquiolitis respiratoria en relación con hábito tabáquico. Nódulo sólido en segmento lateral del lóbulo medio (imagen 245) y los otros dos nódulos sólidos subpleurales de 5 mm en segmento basal posterior de lóbulo inferior derecho (imagen 297) y de 3 mm en la língula (imagen 253), no muestran cambios. Pericardio sin alteraciones. Corazón de tamaño normal. Calcificaciones coronarias. Grandes vasos mediastínicos de trayecto y calibre normales. No se observa linfonodos mediastínicos aumentados de tamaño. Esqueleto torácico sin lesiones de aspecto agresivo. Nódulo de estirpe lipomatosa muscular en la pared torácica lateral derecha, posiblemente lipoma, sin cambios.

IMPRESIÓN:
Control de nódulos pulmonares, estables, con persistencia de la opacidad nodular subsólida dominante del lóbulo inferior izquierdo. Ateromatosis coronaria. Resto sin cambios significativos.